TOMOGRAFÍA COMPUTADA DE TÓRAX

DESCRIPCIÓN DE HALLAZGOS:
Signos de atrofia cortical renal bilateral, con multiples quistes en su interior. Stent en tercio proximal de arteria mesentérica superior, permeable. Aneurisma sacular del lado, aórtico, con diámetro máximo del vaso de 45 mm. Ejes iliofemorales: DERECHO IZQUIERDO Diám mín Calcio Tortuosidad Diám mín Calcio Tortuosidad Iliaca común 16 2 2 11 3 2 Iliaca externa 6 2 2 6.8 2 2 Femoral común 7.4 2-3 2 10.8 2 2 DEFINICIONES Grado calcificación: 0=ausente, 1=leve, 2=moderado, 3=severo (anillo concéntrico) Otros hallazgos: Tráquea y bronquios principales permeables. Enfisema pulmonar moderado y granulomas cálcicos en los vértices pulmonares. Nódulo pulmonar espiculado del lóbulo inferior izquierdo de aproximadamente 11 mm (imagen 240) sin cambios. Derrame pleural leve bilateral, algo mayor a izquierda y mayor que en examen previo. Catéter venoso de hemodiálisis femoral derecho con extremo distal en la unión cavo atrial inferior. Persisten los signos de oclusion crónica de la vena cava superior con abundante desarrollo de colaterales mediastínicas y de la pared torácica. Colección retroperitoneal derecha en relación a músculo psoas, con densidad heterogénea, algunas áreas líquidas y otras hiperdensas de aproximadamente 12 cm en el eje craneocaudal. Líquido peritoneal laminar en goteras parietocólicas. Signos de edema del tejido adiposo de la pared abdominal.

IMPRESIÓN DIAGNÓSTICA:
Esclerosis cálcica avanzada de la válvula aórtica. Engrosamiento nodular del velo posterior de la válvula mitral. Ateromatosis severa y severa tortuosidad de la aorta toracoabdominal. Accesos vasculares iliofemorales de amplitud suficiente. Atrofia renal bilateral con oclusión crónica de arteria renales. Nódulo pulmonar de lóbulo inferior izquierdo de aspecto sospechoso de malignidad. Derrame pleural bilateral, mayor que en examen previo. Hipertrofia ventricular izquierda. Colección de aspecto hemático retroperitoneal derecha.